Hallazgos:
Aorta de configuración normal. Dilatación de aorta ascendente con un diámetro máximo de 4.4 cm. La aorta descendente mide 2.5 cm. Placa de ateroma calcificada en el cayado aórtico en el nacimiento de la arteria innominada. Gruesas calcificaciones en plano de la válvula aórtica que se extienden hasta las vecindades del ostium de la coronaria derecha. Sobre este nivel no se observan placas cálcicas en la aorta ascendente. Ateromatosis de arterias coronarias. Corazón con prominencia del ventrículo izquierdo. Arterias pulmonares de calibre y configuración normal. No se observa linfonodos mediastínicos hiliares aumentados de tamaño. Escasas imágenes de enfisema pulmonar. No se observan nódulos pulmonares. Signos de daño hepático crónico e hipertensión portal. Quiste hepático.

Impresión:
Ateromatosis aórtica y de arterias coronarias. Gruesas calcificaciones en el plano valvular aórtico asociado a dilatación de aorta ascendente, concordante con el diagnóstico de estenosis valvular. Enfisema pulmonar.